Descripción de hallazgos:
Se compara con examen del 2012. Árbol tráqueo-bronquial principal permeable. Grandes vasos mediastínicos de trayecto y calibre normal. Pulmones bien insuflados, sin imágenes de condensación. No se observan nódulos pulmonares sospechosos. No se observa derrame pleural. No se observa linfonodos mediastínicos aumentados de tamaño. Corazón de tamaño normal. Persiste aumento de tamaño del timo, sin variaciones con respecto a controles anteriores.

Impresión:
Examen sin hallazgos sugerentes de diseminación secundaria. Aumento del tamaño tímico, sin cambios.